Hallazgos:
Tráquea y bronquios principales permeables, persiste engrosamiento parietal bronquial difuso leve. Persisten nodulos solidos de similar forma y tamaño (5 mm) ubicados en el segmento apicoposterior del LSI y segmento superior del LII (Imágenes 185 y 177, respectivamente). No han aparecido otros nódulos. No se observa condensación, derrame pleural ni neumotórax. Trazas de enfisema pulmonar centroacinar. Bandas atelectásicas en el segmento superior del lóbulo inferior derecho. Los linfonodos mediastínicos no presentan cambios. Corazón de tamaño normal. Sin derrame pericárdico. Grandes vasos mediastínicos de trayecto y calibre normal. Ateromatosis calcificada de aorta, tronco braquicefalico derecho y vasos coronarios. Esqueleto torácico sin lesiones infiltrativas ni traumáticas evidentes. Dos focos de enostosis en vertebras dorsales. Marcapasos bicameral en la región pectoral izquierda con extremo distal de los electrodos en la orejuela derecha y tercio apical del ventrículo derecho. Reservorio quimioterapia en pared torácica anterior derecha, con extremo de catéter en vena cava superior.

Impresión:
Nódulos en LSI y LII sin cambios significativos respecto al estudio previo. Ateromatosis aortocoronaria y de tronco supraaortico.